Tomografía computada de tórax
Hallazgos: Examen técnicamente adecuado, con buena opacificación de la arteria pulmonar y sus ramas principales. No se observan defectos de llene arteriales compatibles con trombos. Tronco de la arteria pulmonar de calibre normal, mide 27 mm a nivel de la bifurcación. Grandes vasos mediastínicos de calibre trayecto normales. Ateromatosis aórtica y de vasos supraaórticos. Cámaras cardíacas de tamaño normal, con relación ventricular conservada. Severo derrame pericárdico, con espesor de hasta 12 mm. Calcificaciones coronarias. Leve derrame pleural izquierdo, con atelectasias pasivas de los segmentos basales posteriores bilaterales y del lóbulo inferior ipsilateral. Árbol traqueobronquial principal permeable. Leve cuantía de secreciones traqueales. Engrosamiento de las paredes bronquiales. Foco de condensación periférico marginado por vidrio esmerilado en el LII. Pequeño foco periférico en vidrio esmerilado apicoposterior izquierdo. Leve engrosamiento septal liso biapical. Adenopatías subcarinales de hasta 18 mm. No se observan lesiones de aspecto agresivo en esqueleto torácico. Espondilosis dorsal y cambios degenerativos discales multisegmentarios. Fractura antigua del arco anterior de la quinta costilla derecha. Quistes hepáticos de aspecto simple de hasta 25 mm.
Impresión: Sin evidencia de tromboembolismo pulmonar. Neumonía del lóbulo inferior izquierdo. Leve derrame pleural izquierdo. Derrame pericárdico severo. Adenopatías subcarinales. Ateromatosis aortocoronaria y supraaórtica. Quistes hepáticos.